TC de tórax
Hallazgos: Árbol tráqueo-bronquial principal permeable. Grandes vasos mediastínicos de trayecto y calibre normal. Pulmones bien insuflados, sin sombras de condensación ni nódulos. No se observa derrame pleural. Se observa múltiples linfonodos aumentados de tamaño en espacios paratraqueales, subcarinales, paraaorticos, retrocrurales , paracardiacos y axilares. Corazón de tamaño normal.
Impresión: Adenopátias mediastinicas y axilares.